Tomografía computada de tórax

Hallazgos:
Árbol tráqueo bronquial principal permeable. Pulmones adecuadamente insuflados, presenta patrón en mosaico de perfusión bilateral, de predominio basal y posterior, que se acentúa en espiración. Tres pequeños nódulos de 2 mm, en el segmento posterior del lóbulo superior derecho, lingula y basal lateral del lóbulo inferior izquierdo. No se observan imágenes de condensación. Superficies pleurales y pericárdicas sin alteraciones. Corazón de tamaño normal. Grandes vasos mediastínicos de trayecto y calibre normales. Ateromatosis aórtica. No se observan linfonodos mediastínicos aumentados de tamaño. Esqueleto torácico sin lesiones traumáticas ni infiltrativas evidentes.

Impresión diagnóstica:
Patrón de atenuación en mosaico de perfusión, compatible con enfermedad obstructiva de la vía aérea pequeña. Pequeños nódulos pulmonares, de naturaleza indeterminada. Ateromatosis aórtica.